Tomografía computada de tórax
Descripción de hallazgos: Arbol tráqueo bronquial principal permeable. Grandes vasos mediastínicos de calibre y trayecto normal. Nódulos pulmonares sólidos en el segmento ápico posterior y superior en lóbulo inferior izquierdo de hasta 3 mm, de similar tamaño y características. No se identifican focos de condensación. No se observa derrame pleural. No se identifican adenopatías mediastínicas. Silueta cardíaca de tamaño normal. No se identifica lesiones óseas torácicas destructivas. Bocio difuso.
Impresión diagnóstica: Pequeños nódulos pulmonares de etiología benigna, sin cambios significativos.